Hallazgos:
Árbol traqueo-bronquial principal permeable. Pulmones adecuadamente insuflados. Opacidad focal en vidrio esmerilado subpleurales basal izquierda. No se observan focos de condensación ni nódulos sospechosos. Superficies pleurales y pericardio sin alteraciones. Corazón de tamaño normal. Grandes vasos mediastínicos de trayecto y calibre normales. Adenopatías paratraqueales derechas, subcarinales e hiliares izquierdas de hasta 17 mm. No se observan lesiones óseas de aspecto agresivo. Signos de daño hepático crónico. Clips quirúrgicos en lecho vesicular.

Impresión:
Opacidad focal en vidrio esmerilado basal izquierda. Hallazgos imagenológicos inespecíficos para neumonía COVID 19, por lo que se debe incluir este y otros diagnósticos diferenciales.